HALLAZGOS: Árbol traqueo-bronquial principal permeable. Tubo endotraqueal con su extremo a 20 mm de la carina. Condensación y atelectasia del LID. Leve derrame pleural bilateral. Corazón aumentado de tamaño. No se observa derrame pericárdico. Ateromatosis cálcica aórtica y de arterias coronarias. Catéter venoso central yugular derecho con su extremo en vena cava superior. No se observan linfonodos mediastínicos aumentados de tamaño. Gran bocio endotorácico, mayormente a expensas del lóbulo tiroideo izquierdo, con múltiples áreas de aspecto nodular y calcificaciones. Sonda enteral avanzada hasta el cuerpo gástrico. Esqueleto torácico sin alteraciones significativas.
IMPRESIÓN: Condensación y atelectásia del LID. Leve derrame pleural bilateral. Cardiomegalia. Ateromatosis cálcica aórtica y de arterias coronarias. Gran bocio endotorácico, mayormente a expensas del lóbulo tiroideo izquierdo.